Descripción de hallazgos: Árbol tráqueo-bronquial principal permeable. No se observa imágenes de condensación. Nódulo pulmonar sólido, mide 4 mm en el segmento basal anteromedial del lóbulo inferior izquierdo (Imagen 254). No se identifica otros nódulos Superficies pleurales sin alteraciones. No se observa derrame pleural. Corazón de tamaño normal. Pericardio fino. Grandes vasos mediastínicos de trayecto y calibre conservado. No se observa linfonodos mediastínicos aumentados de tamaño. En la unión gastroesofágica se identifica una masa de ulcerada, aparentemente comunicada con el lumen, ya descrito en TC de abdomen y pelvis contemporánea. Focos escleróticos en los cuerpos vertebrales T9-T10, compatibles con enostosis. No se observa lesiones óseas traumáticas ni infiltrativas.
Impresión: Pequeño nódulo pulmonar izquierdo de aspecto indeterminado.